Descripción de hallazgos:
Árbol tráqueo-bronquial principal permeable. Grandes vasos mediastínicos de trayecto y calibre normal. Pulmones bien insuflados, sin sombras de condensación. Persiste un nódulo de 4 mm en el segmento apicoposterior del LSI sin cambios. Leve derrame pleural izquierdo asociado a banda atelectásica. No se observa neumotorax. No se observa linfonodos mediastínicos aumentados de tamaño. Corazón de tamaño normal. Catéter yugular derecho con extremo distal en vena cava superior.

Impresión diagnóstica:
Leve derrame pleural izquierdo.